DESCRIPCIÓN DE HALLAZGOS: Árbol tráqueo-bronquial principal permeable. Grandes vasos mediastínicos de trayecto y calibre normal. Pulmones bien insuflados, sin sombras de condensación. Banda atelectasica subsegmentaria basal izquierda. Nódulo en segmento anterior del LSD, mide 5 mm. Nódulo en segmento superior del LID que mide 3 mm. No se observa derrame pleural. No se identifican linfonodos mediastínicos mayores a 10 mm. Corazón de tamaño normal.
IMPRESIÓN DIAGNÓSTICA: Nódulos pulmonares de aspecto inespecifico, se sugiere controlar con TAC de baja dosis en un año. Atelectasia subsegmentaria basal izquierda.